Tomografía computada de tórax

Descripción de hallazgos:
En el territorio vascular pulmonar, no se observan defectos de llene que sugieran tromboembolismo. El tronco de la arteria pulmonar esta levemente aumentado de tamaño, mide 31 mm. Corazón con aumento de tamaño en las cavidades derechas. Hipertrofia ventricular. Desviación del septo interventricular al lado izquierdo. Aumento de calibre de la vena cava inferior y reflujo a las venas hepáticas. Aorta torácica de trayecto y calibre conservado. Placas de ateroma calcificadas en la pared aórtica y arterias coronarias. Linfonodos hiliares y mediastínicos aumentados de tamaño. Tráquea y bronquios permeables. Signos de enfermedad pulmonar intersticial fibrosa con extensa panalización y bronquiectasias por tracción, con patrón de neumonía intersticial usual. Al comparar con estudio anterior no hay signos de progresión significativa de la enfermedad intersticial. No se observa derrame pleural. No se observan lesiones óseas destructivas. Suturas metálicas esternales. Cambios post cirugía de re-vascularización miocárdica.

Impresión:
Examen negativo para tromboembolismo pulmonar. Signos de sobre carga de volumen y presión de las cavidades derechas. Enfermedad pulmonar intersticial fibrosa con patrón de UIP sin cambios significativos. Linfonodos mediastínicos e hiliares aumentados de tamaño, sin cambios.